Hallazgos:
Traquea y bronquios permeables, de calibre conservado. Bronquio cardiaco como hallazgos incidental. Al comparar con examen anterior ha aumentado levemente el reticulado, la dilatación bronquial correspondiente a bronquiectasias por tracción y las opacidades en vidrio esmerilado que se observaban en estudio previo. No han aparecido focos de condensación. Nódulo de 9 mm. en el lóbulo superior izquierdo sin cambios. Pequeño nódulo de 5 mm. en el lóbulo superior derecho sin variaciones. No se observa derrame pleural. Enfisema pulmonar centro lobulillar y paraseptal en los lóbulos superiores. Grandes vasos de trayecto normal. La aorta ascendente mide 41 mm. y la aorta descendente 28 mm. El tronco de la arteria pulmonar principal mide 33 mm. Corazón de tamaño normal. Pericardio sin alteraciones. Linfonodos hiliares y mediastínicos normales.

Impresión:
Enfermedad pulmonar intersticial sin patrón típico de UIP, con signos de progresión al comparar con estudio anterior. Nódulos pulmonares sin cambios al comparar con estudio previo. Enfisema pulmonar. Leve aumento de calibre de la aorta ascendente. Aumento de calibre del tronco de la arteria pulmonar.